Informe de TC de tórax

Hallazgos:
Se obtiene adecuada representación de arteria pulmonar, principales ramas, segmentarias y subsegmentarias, no demostrándose defectos de llene endoluminales sugerentes de trombos. Arteria pulmonar presenta calibre conservado, mide 28 mm. de diámetro transverso máximo a nivel del tronco. Aorta torácica de trayecto y calibre conservado, con finas pequeñas placas ateromatosas calcificadas en el cayado aórtico. Corazón de tamaño en límite normal máximo, con relación VD-/VI menor de 1. No se identifican adenopatías mediastínicas, hiliares ni axilares. Tráquea y bronquios fuentes de trayecto y calibre conservado, permeables. Se observa leve engrosamiento difuso de la vía aérea, asociado a pequeños divertículos visibles en el bronquio fuente derecho. Volúmenes pulmonares conservados, sin identificarse opacidades en vidrio esmerilado, focos de condensación ni nódulos pulmonares. Pequeñas bulas subpleurales en el vértice pulmonar derecho, la mayor de ellas mide 16 mm. Pequeñas imágenes de aspecto cicatriciales en base pulmonar derecha asociado a fenómenos hipoventilatorios en ambas bases pulmonares.

Impresión diagnóstica:
Examen negativo para TEP agudo. Compromiso difuso de la vía aérea , correlacionar con antecedente de tabaquismo.